Informe de TC de tórax
Descripción de hallazgos: Adecuada opacificación de la arteria pulmonar y de los segmentos proximales de sus ramas segmentarias, con menor representación de las ramas subsegmentarias distales, lo que limita su evaluación a este nivel. No se observan defectos de llene categóricos en el árbol arterial pulmonar compatibles con trombos. Tronco de la arteria pulmonar de 31 mm de diámetro. Dilataciones vasculares pulmonares subsegmentarias periféricas, subpleurales, de predominio en el segmento apico-posterior del lóbulo superior izquierdo. Cardiomegalia a expensas de crecimiento de ambas aurículas, con relación VD/VI < 1. Leve derrame pericárdico. Aorta torácica de calibre conservado. Ateromatosis calcificada aortocoronaria. Adenopatías mediastínicas bilaterales, de hasta 16 mm. Vía aérea principal permeable. Opacidades perihiliares y peribroncovasculares bilaterales, asociadas a engrosamiento septal liso de predominio en ambos lóbulos superiores y opacidades centrolobulillares en vidrio esmerilado aisladas. Nódulo pulmonares bilaterales menores de 5 mm, el de mayor tamaño ubicado en el segmento anterior del lóbulo superior derecho (imagen 103). Derrame pleural bilateral, leve a izquierda y moderado a derecha. Esqueleto torácico sin lesiones.
Impresión: Sin evidencias de tromboembolismo pulmonar, en los segmentos arteriales pulmonares evaluables. Opacidades perihiliares y peribroncovascular bilaterales, asociadas engrosamiento septal liso en ambos lóbulos superiores y derrame pleural bilateral, leve a izquierda y moderado a derecha, sugerentes de edema pulmonar. Leve dilatación del tronco de la arteria pulmonar, con escasas dilataciones arteriales pulmonares subsegmentarias distales, que podrían estar en contexto de hipertensión pulmonar. Cardiomegalia y leve derrame pericárdico. Nódulos pulmonares bilaterales, de naturaleza indeterminada. Ateromatosis aortocoronaria calcificada.